Tomografía computada de tórax

Descripción de hallazgos:
Tráquea y bronquios principales permeables. Sin condensaciones parenquimatosas. Leve enfisema paraseptal y centroacinar. Finas atelectasias subsegmentarias en língula y lóbulo inferior izquierdo. No identifican nódulos pulmonares sospechosos mayores de 4 mm. Pleura y pericardio sin alteraciones. Corazón de tamaño normal. Grandes vasos mediastínicos de calibre y trayecto normal. Placas de ateroma calcificadas en pared aórtica y coronarias. Linfonodos mediastínicos e hiliares menores a 10 mm. Sin lesiones óseas destructivas.

Impresión diagnóstica:
Leve enfisema. Ateromatosis aorto coronaria.